TC de tórax
Hallazgos: Árbol traqueo-bronquial principal permeable. No se observan imágenes de condensación ni nódulos sospechosos. Algunos pequeños nódulos de 2 mm y uno calcificado de 6 mm en la língula. Atelectasias lineales en el lóbulo medio. Superficies pleurales y pericardio sin alteraciones. Corazón de tamaño normal. Grandes vasos mediastínicos de trayecto y calibre normales. No se observan linfonodos mediastínicos aumentados de tamaño. Esqueleto torácico sin lesiones traumáticas ni infiltrativas evidentes. En el hombro izquierdo se observa colección líquida laminar subcoracoidea de 15 mm de espesor con aspecto de bursitis.
Impresión: Atelectasias lineales en el lóbulo medio. Bursitis subcoracoidea hombro izquierdo.